TOMOGRAFÍA COMPUTADA DE TÓRAX
HALLAZGOS: Examen técnicamente adecuado, con buena opacificación de la arteria pulmonar y sus ramas. No se observan defectos de llene en el árbol arterial pulmonar compatibles con trombos. Tronco de la arteria pulmonar de 26 mm de diámetro. Corazón de tamaño conservado. con relación VD/VI < 1. No identifico trombos intracavitarios. Grandes vasos mediastínicos de calibre normal. Calcificaciones parietales en arco aórtico y en origen del tronco braquiocefálico y carótida común izquierda. No se observan linfonodos mediastínicos aumentados de tamaño. Árbol traqueo-bronquial principal permeable. Extenso foco de condensación en el segmento ápico-posterior del lóbulo superior izquierdo y parte del segmento anterior y de la língula, que muestra menor realce del parénquima con el uso de contraste. Se asocia a algunos nódulos centrolobulillares apicales izquierdos, algunos de configuración tipo “árbol en brote”. Engrosamientos septal liso de ambos lóbulos superiores, algo mayor a izquierda. Atelectasia casi completa del lóbulo inferior izquierdo y parcial del segmento basal posterior y medial del LID. Moderado derrame pleural izquierdo y leve derecho, con densidad líquida, sin signos de organización. No se observa derrame pericárdico. Esqueleto torácico sin lesiones agresivas. Tiroides aumentada de tamaño. Numerosas varices periesofágicas.
IMPRESIÓN DIAGNÓSTICA: Examen sin signos de tromboembolismo pulmonar. Foco de condensación en el lóbulo superior izquierdo. Moderado derrame pleural izquierdo y leve a derecha. Atelectasia casi completa del LII. Ateromatosis aórtica y de vasos supraaórticos. Bocio.